ANTECEDENTES CLÍNICOS: Limitación crónica al flujo aéreo. Vía aérea central permeable. Se parénquima pulmonar de volumen y arquitectura conservados, no observo evidencia de enfermedad intersticial ni enfisema significativo, solo pequeñas bulas aisladas. No se observan focos de condensación ni nódulos de aspecto sospechoso. Superficie pleural sin alteraciones. Corazón de tamaño normal. Grandes vasos mediastínicos de calibre y trayecto conservados. Placas de ateroma calcificados en las arterias coronarias. No se observa adenopatías mediastínicas ni hiliares. Cambios degenerativos de la columna dorsal, principalmente dado por osteofitos prominentes anterolaterales. En el cuerpo vertebral T8, existe una lesión esclerótica bien delimitada, de aspecto no agresivo, la cual mide hasta 10 mm.

IMPRESIÓN:
Ateromatosis coronaria.